Tomografía computada de tórax
Hallazgos: Árbol tráqueo-bronquial principal permeable. Grandes vasos mediastínicos de trayecto y calibre normal. Derrame pleural bilateral moderado mayor a derecha. Condensación global del lobulo inferior derecho y del parénquima pulmonar del lobulo inferior izquierdo adyacente al derrame. Áreas en vidrio esmerilado que probablemente corresponden a hipoventilación. No se observa linfonodos mediastínicos aumentados de tamaño. Corazón de tamaño normal. Catéter venoso central con su extremo distal en aurícula derecha. Sonda transesofágica con su extremo distal en estomago.
Impresión: Derrame pleural bilateral mayor a derecha. Condensación del lobulo inferior derecho que puede corresponder a neumonia y condensación periférica del lobulo inferior izquierdo posiblemente por atelectasia pasiva.